TC de tórax
Hallazgos: Se obtiene contraste adecuado de la arteria pulmonar y sus ramas. No se observa defecto de llene sugerente de trombo hasta ramas segmentarias. Cámaras cardiacas de tamaño normal. Relación VD/VI menor a 1. Tronco de la arteria pulmonar de calibre normal. Arbol traqueobronquial principal permeable. No se observa derrame pleural. No se observa neumotórax. Finas bandas atelectasicas en el lobulo medio.
Impresión diagnóstica: Examen negative para tromboembolismo pulmonar.